TC de tórax

Hallazgos:
Tráquea con secreciones. Bronquios principales permeables. Opacidades en árbol en brote y focos de condensación centrolobulillar en el lóbulo medio, segmento basal anterior del lóbulo inferior derecho y segmento basal posterior del lóbulo inferior izquierdo. Superficies pleurales lisas. Corazón de tamaño normal. Pericardio sin alteraciones. Grandes vasos mediastínicos de calibre normal, permeable. El tronco de la arteria pulmonar mide 29 mm. Linfonodos mediastínicos de tamaño dentro de límites normales. No se identifica lesiones óseas destructivas.

Impresión:
Focos de relleno alveolar y en vidrio esmerilado peribronquial parcheados bilaterales, posiblemente de origen inflamatorio.